DESCRIPCIÓN DE HALLAZGOS: Árbol traqueo-bronquial principal permeable. Pulmones adecuadamente insuflados, sin imágenes de condensación. Nódulo solidó de 6 mm en el segmento lateral del lóbulo medio. Bandas atelectásicas lineales de ambos lóbulos superiores, principalmente de sus segmentos posteriores, de aspecto secuelar, asociadas a bronquiectasias cilíndricas. Superficies pleurales y pericardio sin alteraciones. Corazón de tamaño normal. Grandes vasos mediastínicos de trayecto y calibre normales. Linfonodo paratraqueal superior derecho, parcialmente calcificado, de 9 mm. Esqueleto torácico sin lesiones.
IMPRESIÓN: Nódulo sólido en el segmento lateral del lóbulo medio, inespecífico.